INFORME DE TC DE TÓRAX
HALLAZGOS: Examen técnicamente adecuado, con buena opacificación de la arteria pulmonar y sus ramas. No se observan defectos de llene en el árbol arterial pulmonar compatibles con trombos. Tronco de la arteria pulmonar de 26 mm de diámetro. Cámaras cardiacas de tamaño conservado, con relación VD/VI < 1. Grandes vasos mediastínicos sin alteraciones. Árbol traqueo-bronquial principal permeable. Algunas opaciades reticulares subpleurales en las porciones declive mayor a derecha. Banda ataelectásica basal izquierda. No se observan imágenes de condensación ni nódulos sospechosos. No se observan linfonodos mediastínicos aumentados de tamaño. Superficies pleurales y pericardio sin alteraciones. Esqueleto torácico sin lesiones traumáticas ni infiltrativas evidentes. Cambios degenerativos en la columna dorsal. Sonda enteral con extremo distal en estómago.
IMPRESIÓN: Examen sin evidencias de tromboembolismo pulmonar. Banda atelectásica basal izquierda. Escaso retículo subpleural en porciones declive, inespecífico.